TOMOGRAFÍA COMPUTADA DE TÓRAX

HALLAZGOS:
Se obtiene adecuado contraste de la arteria pulmonar. Esta presenta un diámetro de 2.8 cm previo a su bifurcación. No se observan defectos de llene sugerentes de trombos. Se observan múltiples nódulos pulmonares, sin cambios con respecto a examen previo. Ha aumentado el patrón en vidrio esmerilado bilateral y el aumento de grosor del intersticio peribroncovascular. En la língula se observa una imagen quística de 15 mm. En el segmento basal lateral del lóbulo inferior izquierdo se observan cambios cicatriciales y sutura metálica en relación a la biopsia reciente. Apareció derrame pleural bilateral de leve a moderada cuantía. Adenopatías mediastínicas pretraqueales y en la ventana aortopulmonar, alcanzando un diámetro máximo en su eje axial de hasta 10 mm. Árbol traqueobronquial permeable. Corazón levemente aumentado de tamaño en forma global. Aorta de trayecto y calibre habitual.

IMPRESIÓN:
Múltiples nódulos pulmonares bilaterales asociado a adenopatías mediastínicas, hallazgo que pudiese estar en contexto de implantes secundarios o desorden linfoproliferativo. El aumento del compromiso en vidrio esmerilado y el grosor del intersticio axial puede traducir edema cardiogénico, infección o SDRA.